Informe de TC de tórax
Hallazgos: Árbol traqueo-bronquial principal permeable. Atelectasia de los segmentos basales del LID y subsegmentarias basales a izquierda. No se observa focos de condensación. Nódulo sólido de 5 mm en el segmento apical del lóbulo superior derecho (imagen 107). Dos nódulos calcificados de hasta 5 mm en el lóbulo superior derecho y basal izquierdo, benignos. Leve derrame pleural a derecha y laminar a izquierda. No se identifica neumotórax. Corazón de tamaño normal. Calcificaciones coronarias. Leve cantidad de líquido pericárdico. Grandes vasos mediastínicos de trayecto y calibre normales. Placas calcificadas parietales aórticas y de vasos supraaórticos. Catéter venoso yugular derecho con extremo distal en vena cava superior. Adenopatías diafragmáticas anteriores derechas de hasta 7 mm. No se observan otros linfonodos mediastínicos, hiliares ni axilares aumentados de tamaño. Esqueleto torácico sin lesiones infiltrativas ni traumáticas. Nódulo tiroideo derecho en 18 mm.
Impresión: Atelectasia parcial basal derecha y subsegmentarias basales izquierdas. Pequeño nódulo pulmonar del LSD, indeterminado. Derrame pleural bilateral leve, mayor a derecha. Ateromatosis aórtica, supraaórtica y coronaria.